Tomografía computada de tórax

Descripción de hallazgos:
Examen técnicamente adecuado, con buena opacificación de la arteria pulmonar y sus ramas principales, lobares y segmentarias. No se observan defectos de llene en el árbol arterial pulmonar compatibles con trombos. Tronco de la arteria pulmonar de 25 mm de diámetro. Relación VD/VI < 1. Ambos valores en rango normal. Corazón de tamaño normal.No hay derrame pericárdico. Grandes vasos mediastínicos de disposición normal.Algunas placas de ateroma en aorta.. No se observan linfonodos mediastínicos aumentados de tamaño. Linfoadenopatía hiliar izquierda de 15mm., inespecífica. Árbol traqueo-bronquial principal permeable. Pulmones adecuadamente insuflados. Bandas atelectásicas bibasales. Derrame pleural laminar bi basal. Calculo de 18mm en la vesícula biliar.

Impresión:
Examen sin evidencias de tromboembolismo pulmonar.